Informe de TC de tórax
Descripción de hallazgos: Vía aérea central permeable. Pulmones poco insuflados. Foco de condensación con broncograma aéreo que compromete el segmento lateral del lóbulo medio, y segmento posterior del lóbulo superior derecho. Opacidad nodular periférica en la língula de 13 mm (imagen 196). Opacidad nodular de 12 mm basal posterior del lóbulo inferior izquierdo (imagen 252). Con respecto al estudio previo el foco de relleno alveolar, y la opacidades nodulares han aumentado de tamaño y se observan mejor definidas. No se aprecian lesiones cavitarias. Banda atelectásica en el lóbulo inferior derecho. Trazas de enfisema. Derrame pleural de leve cuantía a derecha, no presente en estudio previo. Corazón de tamaño global conservado. Grandes vasos mediastino sin alteraciones significativas. No observo adenopatías mediastínicas. En imágenes de abdomen superior se aprecian lesiones hipodensas en el bazo, y cálculo en la vesícula.
Impresión: Múltiples opacidades de relleno alveolar nodulares, consistente con aspergilosis invasiva, de leve mayor tamaño y más definidas respecto a estudio previo. Leve derrame pleural derecho. Lesiones hipodensas esplénicas, de naturaleza incierta. Colelitiasis.